TOMOGRAFÍA COMPUTADA DE TÓRAX

DESCRIPCIÓN DE HALLAZGOS:
Examen limitado por artefacto de movimiento que impide una adecuada visualización de las ramas subsegmentarias. Se obtiene una adecuada opacificación de la arteria pulmonar y sus ramas, no se observan defectos endoluminales sugerentes de trombos. Tronco de la arteria pulmonar de calibre normal (25 mm) Árbol tráqueo-bronquial principal permeable. Grandes vasos mediastínicos de trayecto y calibre normal. Pulmones bien insuflados, sin sombras de condensación ni nódulos. No se observa derrame pleural. No se observa linfonodos mediastínicos aumentados de tamaño. Leve cardiomegalia. No observo derrame pericárdico.

IMPRESIÓN DIAGNÓSTICA:
Examen negativo para TEP. Leve cardiomegalia.